Tomografía computada de tórax

Descripción de hallazgos:
Árbol traqueo-bronquial principal permeable. Traqueocele lateral derecho de 4 mm. D de aumento de tamaño de las masas y nódulos pulmonares bilaterales. P.ej. la base mayor tamaño del lóbulo medio que medía 83 mm, mide 86 mm en el mismo nivel y corto. A izquierda un nódulo que medía 28 mm mide 30 mm y derecha del lóbulo superior una lesión de 26 mm, mide 32 mm. También ha aumentado de tamaño la adenopatía mediastínica. Medía 46 mm en el eje mayor mide 56 mm de es al mismo nivel. No ha aparecido focos de condensación. Derrame pleural laminar derecho. Corazón y grandes vasos sin variaciones. No hay signos tromboembolismo pulmonar. Pericardio sin alteraciones. Corazón de tamaño normal. Lesión en la pared torácica izquierda que compromete el tercer arco costal tiene leve mayor tamaño.

Impresión:
Leve aumento de tamaño de las masas y nódulos pulmonares. Aumento de tamaño adenopatía mediastínica. Leve aumento de tamaño en relación torácica izquierda. Derrame pleural leve derecho sin cambios significativos.